Tomografía computada de tórax
Hallazgos: Arbol tráqueo-bronquial principal permeable. Han aumentado focos de relleno alveolar de aspecto nodular bilaterales peribroncovasculares, comprometiendo todos los lóbulos, de predominio en el lóbulo medio y lóbulo inferior derecho, donde se han hecho más confluentes. No se observa derrame pleural. Leve derrame pericárdico. Corazón de tamaño normal. Grandes vasos mediastínicos de trayecto y calibre conservados. Persiste el compromiso adenopático a nivel cervical inferior, hiliar y mediastínico, sin cambios significativos respecto estudio previo No se identifica lesiones óseas traumáticas ni infiltrativas. Catéter venoso central yugular derecho con extremo distal en vena cava superior.
Impresión: Han aumentado focos de relleno alveolar bilaterales, más confluentes en el lóbulo medio y lóbulo inferior derecho. Resto del examen sin cambios significativos.